TC de tórax

Descripción de hallazgos:
Traquea y bronquios principales permeables. Aorta toráxico de calibre normal, permeable, sin evidencias de disección, como variante anatómica se observa origen común de arterias carótidas comunes. En los segmentos visibles de aorta abdominal existen algunas placas de ateroma calcificadas a nivel infra renal que no generan estenosis significativa. Arteria pulmonar de calibre normal, adecuadamente opacificada. Campos pulmonares bien expandidos, no se observan condensaciones ni nódulos. No se observa derrame pleural. Corazón de tamaño normal. No hay derrame pericardio. No se observan linfonodos mediastínicos aumentados de volumen.

Impresión:
Examen sin evidencias de disección aortica, ateromatosis de aorta abdominal.